ANTECEDENTES CLÍNICOS:
Control nódulo pulmonar del lóbulo inferior derecho y de fracturas costales derechas. Se compara con examen del agosto de 1018.

HALLAZGOS:
Vía aérea principal permeable. No se observa focos de condensación. Persiste sin cambios el nódulo sólido del segmento basal posterior del lóbulo inferior derecho (imagen 178), mide 9 mm. Otros pequeños nódulos subpleurales de 3 mm en el lóbulo superior derecho, inespecíficos y sin cambios. Pequeña área de vidrio esmerilado en el segmento basal posterior del lóbulo inferior izquierdo, inespecífica, posiblemente hipoventilatoria. No se observa derrame pleural. Grandes vasos mediastínicos de calibre normal. Calcificaciones parietales aórticas Corazón de tamaño normal, con calcificaciones las arterias coronarias. No se observa derrame pericárdico. No se observa adenopatías. Fracturas costales derechas anteriores no desplazadas, la mayoría consolidadas y algunas con signos de consolidación en evolución.

IMPRESIÓN:
Nódulo pulmonar del lóbulo inferior derecho, sin cambios. Fracturas costales derechas consolidadas. Ateromatosis aortocoronaria.